Tomografía computada de tórax
Hallazgos: Artefacto de movimiento respiratorio, que limita la evaluación del examen. Arbol traqueobronquial principal permeable. Persisten signos de fibrosis con retículo intralobulillar, bronquiectasias y bronquiolectasias por tracción, e imágenes de panal de predominio subpleural y con gradiente ápicobasal, sin cambios significativos. Leve enfisema paraseptal apical bilateral, sin cambios. Ha aparecido mayor vidrio esmerilado y mosaico en ambos campos pulmonares, de predominio en lóbulos superiores. En el segmento apical del LSD se identifica un foco de condensación peribroncovascular, de aspecto pseudonodular. Superficies pleurales y pericardio sin alteraciones. No se observa derrame pleural. Corazón de tamaño normal. Calcificaciones coronarias. Aorta y tronco de la arteria pulmonar de calibre normal. Persisten adenopatías paraesofágicas derechas, sin cambios significativos. Han aparecido múltiples fracturas costales bilaterales, en diferentes estadios de consolidación. Incidentalmente se aprecia cálculo renal derecho, no obstructivo.
Impresión: Imágenes de vidrio esmerilado y pequeño foco de condensación peribroncovascular en LSD, posiblemente en contexto inflamatorio-infeccioso. Enfermedad pulmonar intersticial difusa secundaria, patrón consistente con UIP, sin cambios significativos. Adenopatías paraesofágicas derechas, inespecíficas, sin cambios. Enfisema pulmonar leve, sin cambios. Fracturas costales bilaterales. Ateromatosis coronaria. Nefrolitiasis derecha, no obstructiva.